Hallazgos: Árbol traqueo bronquial principal permeable. Adecuada expansión de ambos campos pulmonares. No se observan focos de condensación ni masas. Granulomas calcificados en ambos lóbulos superiores, sin cambios. Nódulo del segmento apical del lóbulo superior derecho, de 5 mm, sin cambios. El pequeño nódulo subpleural adyacente a la cisura menor actualmente no es visible. El nódulo subpleural en el segmento posterobasal del lobulo inferior izquierdo actualmente no es visible. El resto de las opacidades nodulares subpleurales no han cambiado en tamaño ni en densidad. No se observan signos de compromiso intersticial. Grandes vasos de calibre normal. Ateromatosis aórtica y de arterias coronarias. Nódulo con densidad de partes blandas en el cuarto espacio intercostal izquierdo, sin remodelación de las corticales adyacentes, sin cambios. Corazón aumentado de tamaño. Linfonodos hiliares y mediastínicos de tamaño normal.
Impresión diagnóstica: Pequeños nódulos y opacidades nodulares pulmonares, de aspecto tomográfico indeterminado, algunos actualmente no visibles y el resto sin cambios significativos. Ateromatosis aórtica y de arterias coronarias. Corazón aumentado de tamaño. Posible neurofibroma del cuarto espacio intercostal izquierdo.